TC de tórax

Descripción de hallazgos:
Tubo endotraqueal bien situado. Moderado derrame pleural bilateral, mayor a izquierda, sin signos de tabicación y asociado a atelectasias pasivas en los lóbulos inferiores, sin cambios respecto al examen previo. Placas pleurales en los tercios superiores torácicos sin cambios. Mínimo neumotórax apical izquierdo y anterior derecho. Corazón de tamaño normal. Derrame pericárdico leve, de similar cuantía que el examen previo. Aorta de calibre normal. Tronco de la arteria pulmonar mide 25 mm. Ateromatosis cálcica aorto-coronaria. Persiste imagen de placas calcificadas de arteria subclavia izquierda con estenosis asociada de un 50 a 70%, sin cambios. No se observan linfonodos mediastínicos mayores a 10 mm. Catéter venoso central derecho con extremo distal a nivel de la cava superior. Se observan dos tubos de drenaje a nivel de mediastino anterior con extremos distales a nivel del espacio retro-esternal y prevascular sin cambios. Tercer tubo de drenaje a nivel del tercio superior del hemitórax izquierdo No se observan cambios inflamatorios adyacentes al trayecto de estos drenajes. Sonda enteral con extremo distal en estómago. Enfisema subcutáneo de la pared anterior torácica. Cambios postquirúrgicos en el mediastino y región esternal. Se ha definido una pequeña colección retro-esternal superior en el espacio prevascular, en relación a la región superior de la mamaria que mide 36 x 22 mm, sin captación de medio de contraste, de aspecto residual. Ha regresado casi completamente el gas en el mediastino.

Impresión diagnóstica:
Derrame pleural bilateral asociado a atelectasias pasivas descritas sin cambios respecto al examen previo. Derrame pericárdico de cuantía leve, sin cambios. Colección del espacio prevascular postquirúrgica que puede ser residual de un pequeño sangramiento.